TC de tórax
Descripción de hallazgos: Se ha instalado una endoprotésis esofágica que se encuentra permeable y con una sonda nasoenteral en su lumen. Ha disminuido de tamaño la colección pleural derecha fundamentalmente a expensas de su contenido aéreo, la que actualmente mide 8.1 x 5.4 x 4.2 cm en sus ejes anteroposterior, transverso y longitudinal respectivamente, presentando nivel hidroaéreo y un tubo de drenaje en su interior, que se exterioriza a través de primer espacio intercostal derecho. Ha disminuido de volumen el derrame pleural derecho y actualmente no se observa el pig tail visible en examen previo. Persiste las bandas atelectásicas bibasales y la condensación del segmento superior del lóbulo inferior derecho. Árbol traqueo bronquial principal permeable. Grandes vasos del mediastino de trayecto y calibre normal, con una imagen de trombo pequeña en la vena braquiocefálica derecha, con extensión a la cava superior. No se observa linfonodos mediastínicos mayores de 10 mm. Corazón de tamaño normal.
Impresión: Control de fístula gastropleural derecha que muestra disminución de volumen de la colección pleural en el lóbulo superior del mismo lado. Trombo no oclusivo de la vena braquiocefálica derecha con extensión a la cava superior.